TC de tórax
Hallazgos: Tráquea y bronquios principales permeables. Campos pulmonares disminuidos de volumen mayor a derecha. Ascenso del hemidiafragma derecho. Opacidades en vidrio esmerilado asociado a la presencia de bronquiectasias varicosas con compromiso predominante de ambos lóbulos inferiores y lóbulo medio, y que no han variado en forma significativa con respecto estudio previo. Escaso retículo en relación a las áreas de vidrio esmerilado. No se observa panal. Brronquiolectasias y quistes subpleurales de hasta 21mm en segmentos anteriores de ambos lóbulos superiores. No se identifican imágenes de condensación. No se observa derrame pleural. Pericardio sin alteraciones. Grandes vasos mediastínicos de calibre y trayecto conservado. Tronco de arteria pulmonar de 26 mm. Corazón de tamaño normal. No se identifica linfonodos mediastínicos ni hiliares aumentados de tamaño. Esófago dilatado y con contenido. Esqueleto torácico sin lesiones infiltrativas ni destructivas evidentes.
Impresión: Hallazgos compatibles con enfermedad pulmonar intersticial difusa con elementos de fibrosis (NSIP fibrosante), sin cambios significativos. Considerar en contexto de colagenopatía dado antecedentes. Dilatación esofágica.